TC de tórax
Descripción de hallazgos: Árbol traqueo-bronquial principal permeable. Pulmones adecuadamente insuflados, no se observa imágenes de condensación. Nódulos pulmonares bilaterales, sin cambios significativos respecto a examen previo. Superficies pleurales y pericardio sin alteraciones. Corazón de tamaño normal. Grandes vasos mediastínicos de trayecto y calibre normales. Secuelas de trombosis con estenosis en el tronco venoso braquiocefálico izquierdo. No se observan linfonodos mediastínicos aumentados de tamaño. Tiroides aumentada de tamaño en forma difusa con múltiples nódulos hipodensos, similar a estudio previo. Esqueleto torácico sin lesiones traumáticas ni infiltrativas evidentes. Espondilosis dorsal.
Impresión: Nódulos pulmonares bilaterales, sin cambios significativos respecto a examen previo. Bocio y nódulos tiroideos